Tomografía computada de tórax

Descripción de hallazgos:
Tubo traqueal en posición alta, a 8 cm de la carina. Secreciones bronquiales. En el parénquima persiste extensa condensación en ambos lóbulos inferiores, algo mayor a derecha. Han disminuido algunas opacidades en vidrio esmerilado peribronquiales en el lóbulo superior derecho. No se observa derrame pleural. Grandes vasos de trayecto y calibre conservado. Corazón de tamaño normal. Pericardio sin alteraciones. Vía venosa con extremo en vena cava superior. Linfonodos hiliares y mediastínicos normales.

Impresión diagnóstica:
Persistencia de la condensación de ambos lóbulos inferiores. Tubo traqueal en posición alta.